HALLAZGOS: Árbol traqueo-bronquial principal permeable. No se observa foco de condensación. Bulla subpleural en segmento basal posterior de lóbulo inferior derecho (imagen 236). Bandas atelectásicas basales en ambos lóbulos inferiores. En segmento medial de lóbulo medio se observa nódulo solido de 6 mm de diámetro (Imagen 149), con características de linfonodo. Nódulos densamente calcificados de aspecto residual. No se observa derrame pleural. Corazón de tamaño normal. Grandes vasos mediastínicos de calibre y tamaño conservados. Calcificaciones parietales en aorta, troncos supraorticos y vasos coronarios. No se observa linfonodos mediastínicos mayores a 10 mm. Esqueleto torácico sin lesiones traumáticas ni infiltrativas.
IMPRESIÓN DIAGNÓSTICA: Sin evidencia de fibrosis pulmonar. Esperable calcificación vascular aortocoronaria.